Informe de TC de tórax
Hallazgos: Importantes artefactos por movimiento respiratorio. Adecuada opacificación de la arteria pulmonar. El tronco de la arteria pulmonar mide 32 mm de diámetro, sobrepasando el diámetro aórtico. Cámaras cardiacas aumentadas de tamaño, conservado una relación VD/VI < 1. Calcificaciones de arterias coronarias y del anillo valvular aórtico. Calcificación leve de la pared de la aorta torácica y troncos supraaórticos. No se aprecia derrame pericárdico. Árbol traqueobronquial principal permeable. Algunas secreciones adosadas a la pared de la tráquea. Opacidades en vidrio esmerilado bilaterales , más evidentes en porciones declive posiblemente por hipoventilación. Opacidad de relleno alveolar nodulares periféricas subpleurales, algunas en vidrio esmerilado y otras sólidas, de hasta 12 mm. Adenopatías mediastínicas multicompartimentales no confluentes de hasta 16 mm. Adenopatías hiliares derechas de hasta 18 mm. No se identifican lesiones óseas traumáticas ni destructivas.
Impresión: Opacidades pulmonares en vidrio esmerilado, y alguna nodulares de relleno alveolar, probablemente de naturaleza inflamatoria infecciosa. Adenopatías mediastínicas multicompartimentales e hiliares derechas, posiblemente reactivas. Ateromatosis aortocoronaria y de vasos supraaórticos. Adenopatías hilares derechas y mediastínicas. Cardiomegalia. Signos de hipertensión pulmonar.